TC DE TÓRAX
HALLAZGOS: Los nódulos pulmonares ubicados en el segmento superior del lóbulo inferior derecho y segmento lateral de este mismo lóbulo no presentan cambios al comparar con estudio anterior, miden 4 y 5 mm. Pequeño engrosamiento en el plano de la cisura menor, también sin variación. No han aparecido otros nódulos. No se observan focos de consolidación pulmonar. Corazón de tamaño normal, sin derrame pericárdico. La aorta ascendente mide 33 mm y la aorta descendente 24 mm. La arteria pulmonar principal mide 24 mm. Linfonodos mediastínicos de tamaño normal.
IMPRESIÓN: Nódulos pulmonares derechos estables al comparar con estudio de agosto del 2011.